TC de tórax

Hallazgos:
Arbol tráqueo bronquial principal de calibre normal, permeable. Volúmenes pulmonares conservados. Se identifica numerosos nodulos pulmonares distribuidos en todos los lóbulos pulmonares (al menos 14) entre 3 y 5 mm de diámetro, algunos solidos y otros en vidrio esmerilado. No se observa imágenes de condensación ni masas. No hay derrame pleural ni neumotórax. Corazón de tamaño normal, sin derrame pericárdico. Calcificaciones parietales en las arterias coronarias. Aorta torácica y arteria pulmonar de calibre normal, con calcificaciones parietales en el arco aórtico. No se observa linfonodos mediastínicos mayores de 10 mm.

Impresión:
Nódulos pulmonares bilaterales de naturaleza indeterminada. Ateromatosis de las arterias coronarias y la aorta torácica.